Informe de TC de tórax
Hallazgos: Árbol tráqueo bronquial principal permeable. No se observan imágenes de condensación. Nódulo calcificado en segmento basal posterior del LII sin cambios, de aspecto benigno. No se observan otros de nódulos de aspecto sospechoso. Patrón reticular periférico basal de similar cuantía que en examen previo. Enfisema centrolobulillar y paraseptal leve en lóbulos superiores con algunas bulas en ápices sin cambios. Superficie pleural y pericardio sin alteraciones. Reservorio de quimioterapia en tejido subcutáneo del pectoral mayor derecho con su extremo distal en vena cava superior. No se observa linfonodos mediastínicos aumentados de tamaño. Lesión hipodensa de 5 mm en T4 sin cambios respecto a estudio previo. No se observan lesiones óseas traumáticas ni destructivas en esqueleto torácico.
Impresión: Examen sin evidencias de diseminación de tumor conocido. Enfisema pulmonar leve, asociado a leve fibrosis, sin cambios.